TC de tórax

Hallazgos:
Adecuada opacificación de la arteria pulmonar y sus ramas. No se observan defectos de llene en el árbol arterial pulmonar compatibles con trombosis. El tronco de la arteria pulmonar de 29 mm de diámetro. Corazón de tamaño conservado con una relación VD/ VI < 1. Aorta permeable y de calibre conservado. Ateromatosis calcificada aórtica. No se observan linfonodos mediastínicos mayores a 10 mm. Tráquea y bronquios principales permeables. Bandas atelectásicas subsegmentarias basales del lóbulo inferior derecho y lóbulo medio. No se observan focos de condensación o nódulos pulmonares. Dilatación del sistema ácigos y hemiácigos, de similares condiciones que en estudio previo. Hernia de Bochdalek derecha,no complicada, sin cambios. Tiroides aumentada de tamaño, con nódulo izquierdo sin cambios. No se observan lesiones óseas traumáticas ni destructivas. Quistes simples renales.

Impresión:
Examen sin evidencia de trombo embolismo pulmonar. Ateromatosis aórtica. Hernia de Bochdalek derecha no complicada.